Descripción de hallazgos:
Tráquea y bronquios de calibre normal, permeables. Nódulo subpleural en segmento basal lateral de 5 mm que no ha variado respecto del control previo (img337) Persisten granulomas calcificado pulmonares bilaterales, sin cambios. No hay evidencias de derrame pleural. Corazón de tamaño normal. Arteria pulmonar de calibre conservado. Aorta de calibre normal, con placas de ateroma en las paredes. No se han agregado adenopatías mediastínicas ni axilares. Resto sin variación.

Impresión diagnóstica:
Nódulo subpleural en lóbulo inferior derecho, estable. No hay variaciones significativas respecto del control previo del 13 de junio del 2017.